TOMOGRAFÍA COMPUTADA DE TÓRAX
DESCRIPCIÓN DE HALLAZGOS: Árbol traqueobronquial principal permeable. No se observa focos de condensación. Pequeño nódulo subpleural de 3 mm en el segmento basal lateral del lóbulo inferior izquierdo (imagen 240). Superficies pleurales y pericardio sin alteraciones. Corazón de tamaño normal. Grandes vasos mediastínicos de calibre y trayecto normales. No se observa linfonodos mediastínicos aumentado de tamaño. Esqueleto torácico sin lesiones traumáticas ni infiltrativas evidentes.
IMPRESIÓN: Pequeño nódulo pulmonar del lóbulo inferior izquierdo, de naturaleza indeterminada.